Tomografía computada de tórax

Descripción de hallazgos:
Aorta torácica ascendente elongada y de calibre conservado. Mide 3.6 cm en su porción sinusal, 3.5 cm en aorta ascendente proximal y 3.3 cm en aorta ascendente distal. El arco aórtico también presenta calibre normal, mide 3.3 cm. Se observa gran dilatación aneurismática a nivel de aorta descendente (39 mm distal al origen de la arteria subclavia izquierda), mide 6.5 cm en su eje transverso y 5.5 cm de longitud. Se encuentra parcialmente trombosado y presenta paredes irregulares. No se observan hematomas murales ni puntos de sangrado activo. Multiples placas parietales aórticas, de troncos supraaórticos y arterias coronarias. Tronco de la arteria pulmonar de 27 mm de diámetro. Cardiomegalia con aumento de tamaño de ventrículo izquierdo, Adenopatías mediastínicas, la mayor en ubicación paratraqueal inferior derecha. Árbol traqueo-bronquial principal permeable. Moderado derrame pleural bilateral con atelectasia pasiva de segmentos adyacentes. Cateter venoso con extremo distal en vena cava superior.

Impresión diagnóstica:
Aneurisma de la aorta torácica descendente parcialmente trombosado. Dado tamaño y paredes irregulares presenta alto riesgo de rotura. Ateromatosis aórtica, de troncos supraaórticos y arterias coronarias Cardiomegalia. Adenopatías mediastínicas Moderado derrame pleural bilateral